Descripción de hallazgos: Árbol traqueo-bronquial principal permeable. Opacidades reticulares pulmonares bilaterales, de predominio basal y periférico, asociadas a bronquiolectasias por tracción, con algunos focos de panalización en lóbulo medio y lóbulo inferior derecho. Superficies pleurales y pericardio sin alteraciones. Corazón aumentado de tamaño. Gran colección líquida mediastínica que se extiende a la región posterolateral derecha, y que abarca desde el nivel del manubrio esternal hasta el nivel del diafragma. Mide aproximadamente 170 x 71 x 58 mm en sus diámetros longitudinal, transverso y antero-posterior. Grandes vasos mediastínicos de trayecto y calibre normales. Placas de ateroma calcificacadas parietales aórticas. No se observan linfonodos mediastínicos aumentados de tamaño. Esternotomía con suturas metálicas bien posicionadas. Imagen nodular hipodensa de 11 mm. en el lóbulo tiroideo izquierdo.
Impresión: Colección mediastínica. Signos de enfermedad pulmonar intersticial. Cambios postquirúrgicos esternales.